Informe de TC de tórax

Hallazgos:
Enfisema subcutáneo submandibular asociado a un aumento de volumen de las partes blandas pretraqueales. Tubo oro traqueal bien posicionado. La tráquea presenta un calibre esyenotico focal de aproximadamente 1 cm. distal al cartílago cricoides presentándo en su porción más proximal e inmediatamente caudal a la glándula tiroides imagen sugerente de un pequeño hematoma de aproximadamente 1.4 cm de espesor, asociado a aumento de la atenuación del tejido adiposo adyacente. Numerosos linfonodos peritraqueales no mayores a 10 mm. Resto del arbo tráqueo bronquial se observa de trayecto y calibre conservado, permeable. En parénquima pulmonar se observan condensaciones atelectásicas hacia los segmentos basales posterior y lateral derecho y superior del lóbulo inferior derecho, y de menor cuantía hacia el segmento basal posterior del lóbulo inferior izquierdo, con imagen de broncograma aéreo en forma bilateral. Hacia las porciones dependientes de ambos lóbulos inferiores mayor a derecha y segmento posterior del lóbulo superior derecho se observan nódulos centrolobulillares en vidrio esmerilado. Corazón de tamaño normal. No observo derrame pericárdico. Troncos arteriales supraaórticos sin alteraciones evidentes. Vía venosa central a nivel de vena cava superior.

Impresión:
Control de traqueosplastía con pequeño hematoma peritraqueal proximal, adyacente a zona de estenosis traqueal focal. Nódulos centrolobulillares en vidrio esmerilado en ubicaciones descritas pueden estar en el contexto de aspiración postoperatoria reciente. Condensaciones atelectásicas bibasales.